Tomografía computada de tórax

Descripción de hallazgos:
Árbol tráqueo-bronquial principal de calibre normal y permeable. Pulmones poco insuflados, sin condensación. En ambas bases existe escaso retículo intralobulillar y engrosamientos septales, que impresionan esperables a la edad del paciente. Algunas pequeñas opacidades bibasales, de escasao tamaño, inespecificas. No hay derrame pleural ni neumotórax. Aorta toráxica, troncos arteriales supra aorticos y arteria pulmonar de calibre normales. Ateromatosis calcica de aorta. Corazón de tamaño normal, sin derrame pericardico. Calcificaciones coronarias. No se observa linfonodos mediastínicos mayores a 10 mm. Fractura parcialmente desplazada en el arco anterior de la 7 ma costilla derecha.

Impresión:
Fractura 7 ma costilla derecha. Ateromatosis calcica de arterias coronarias y aorta toráxica.